Hallazgos:
Artefacto por movimiento respiratorio y por endurecimiento del haz dado por elementos metálicos de fijación en columna cérvico-dorsal, en relación osteólisis y fracturas vertebrales, lo que disminuye la calidad imagen. Vía aérea principal permeable, con algunas secreciones en la tráquea distal. No se observa focos de condensación ni nódulos sospechosos. Leve engrosamiento del intersticio axial y algunos septos lisos en los lóbulos inferiores, asociados a opacidades peribroncovasculares en vidrio esmerilado. Bronquiolectasias por tracción y engrosamiento pleuropulmonar en la periferia del lóbulo superior izquierdo, de aspecto post actínico. No se observa derrame pleural. No hay representación de la vena yugular interna derecha y existe desarrollo de colaterales venosas en la pared torácica anterosuperior izquierda. Imágenes hiperdensas en ramas de la arteria pulmonar para el segmento anterior del lóbulo superior derecho y ramas subsegmentarias del lóbulo medio, basal medial del lóbulo inferior derecho y del lóbulo superior izquierdo. Corazón aumentado de tamaño, a expensas de las cámaras derechas. No se observa derrame pericárdico. Imagen lineal hipodensa subendocárdica apical en el VI asociada a adelgazamiento de la pared. En el lumen de la aurícula derecha, adyacente al septo interauricular se observa un nódulo hipodenso, con finas imágenes hiperdensas en la superficie, mide 10 mm. El tronco arteria pulmonar de calibre normal, mide 23 mm. Calcificaciones parietales aórticas, coronarias y en los troncos supraaórticos, determinando oclusión del segmento proximal de la arteria subclavia izquierda, la que muestra flujo hacia distal. No se observa adenopatías mediastínicas. Linfonodos cervicales inferiores derechos y axilares bilaterales aumentados de tamaño hasta 16 mm. Secuelas de fracturas costales anteriores derechas. Bocio nodular.

Impresión:
Algunos signos de edema pulmonar. Dilatación de cámaras cardíacas derechas. Signos de trombosis venosa crónica yugular derecha. Ateromatosis aortocoronaria y de troncos supraaórticos, con oclusión del segmento proximal de la arteria subclavia izquierda. Adenopatías cervicales inferiores derechas y axilares bilaterales. Embolías segmentarias y subsegmentarias pulmonares bilaterales de cemento vertebral. Secuela isquémica apical en el VI. Nódulo intraluminal en aurícula derecha, sugerente de trombo, de aspecto no reciente.